INFORME DE TC DE TÓRAX
DESCRIPCIÓN DE HALLAZGOS: Vía aérea principal permeable, de calibre normal. No se observa focos de condensación ni nódulos de carácter sospechoso. Grandes vasos mediastínicos de calibre normal. Corazón de tamaño normal, no se observa derrame pericárdico. No se identifica derrame pleural ni adenopatías. Sin lesiones óseas de carácter agresivo. Pequeña imagen focal hipodensa hepática en el segmento II, posiblemente quiste.
IMPRESIÓN: Sin hallazgos patológicos.